Informe de TC de tórax

Descripción de hallazgos:
Árbol tráqueo bronquial principal permeable. Bronquiectasias con impactación mucosa del lóbulo medio y língula, sin cambios respecto a examen previo. Se observa impactación mucosa en bronquios subsegmentarios de segmento basal posterior del lóbulo inferior izquierdo. Grandes vasos mediastínicos de calibre conservado. El tronco de la arteria pulmonar mide 22 mm, la aorta ascendente 24 mm y la descendente 20 mm. Pulmones adecuadamente insuflados. No se observa derrame pleural. No se observa linfonodos mediastínicos, hiliares ni parietales aumentados de tamaño. Corazón de tamaño normal. Leve cantidad de líquido pericárdico. Reservorio de quimioterapia con catéter con extremo distal en aurícula derecha.

Impresión:
Bronquiectasias e impactación mucosa en bronquios subsegmentarios basales. Leve derrame pericárdico.